TOMOGRAFÍA COMPUTADA DE TÓRAX
DESCRIPCIÓN DE HALLAZGOS: Árbol tráqueo-bronquial principal permeable. Grandes vasos mediastínicos de trayecto y calibre normal. Pulmones bien insuflados, sin sombras de condensación. Pequeño nodulo de 4,8 mm de diámetro en el segmento apicoposterior del lobulo superior izquierdo, sin cambios con respecto a control previo. No se observa derrame pleural. No se observa linfonodos mediastínicos aumentados de tamaño. Tejido timico en mediastino prevascular, sin cambios. Corazón de tamaño normal.
IMPRESIÓN DIAGNÓSTICA: Control Ca testicular. Pequeño nodulo pulmonar en el lobulo superior izquierdo, sin cambios.